Informe de TC de tórax

Hallazgos:
Tráquea y bronquios permeables. Pulmones hipoinsuflados. Leve derrame pleural bilateral mayor a derecha y atelectasia pasiva en los lóbulos inferiores asociados al derrame. Disminución de volumen parcial del lóbulo medio, no obstructiva. Grandes vasos del mediastino de trayecto normal. Arteriosclerosis aórtica. Aumento del calibre del tronco de la arteria pulmonar, mide 32 mm. Corazón aumentado de tamaño. Pericardio sin alteraciones. Linfonodos hiliares y mediastínicos de tamaño normal. Fracturas costales antiguas. Edema superficial de pared torácica. Adenapatías axilares bilaterales.

Impresión:
Leve derrame pleural bilateral y atelectasia pasiva de lóbulos inferiores. Edema superficial de la pared torácica. Atelectasia parcial del lóbulo medio. Cardiomegalia. Aumento de calibre del tronco de la arteria pulmonar. Adenopatías axilares. Arteriosclerosis aórtica.